Hallazgos:
Vía aérea principal permeable. Engrosamiento bronquial difuso, que predomina en el lóbulo inferior derecho. La opacidad de los segmentos basales del LID es de menor extensión, actualmente representa con una atelectasia organizada en el segmento basal posterior. Bandas atelectásicas en segmento posterior del LID y de la língula sin mayores cambios. Enfisema centrolobulillar bilateral moderado, de similares características. Cambios de aspecto cicatricial en el segmento apicoposterior del LSI estable. Sin derrame pleural. Corazón de tamaño normal, sin derrame pericárdico. Grandes vasos mediastínicos de trayecto calibre habitual. Ateromatosis cálcica aórtica y de arterias coronarias. No se observan adenopatías mediastínicas. El lóbulo tiroideo derecho con pequeñas calcificaciones, sin cambios. Sin lesiones óseas de aspecto agresivo.

Impresión diagnóstica:
Opacidad basal derecha de menor extensión, atelectasia residual. Moderado enfisema pulmonar centrolobulillar, sin cambios significativos. Resto del estudio no presenta variación.